TC de tórax

Hallazgos:
Vía aérea principal permeable. Pequeño traqueocele posterolateral superior derecho. Leve engrosamiento de las paredes bronquiales en los lóbulos superiores. Fina imagen alargada con densidad de partes blandas en la pared del bronquio fuente izquierdo, parcialmente calcificada, que protruye hacia el lumen, de naturaleza indeterminada. Enfisema paraseptal bilateral leve. No se observa focos de condensación. Opacidad nodular de 8 mm en el segmento apical del lóbulo superior derecho (imagen 18). Patrón de atenuación en mosaico pulmonar bilateral, con vidrio esmerilado difuso de distribución en parche y áreas hipodensas en el parénquima con menor número de estructuras vasculares, que corresponden a áreas de atrapamiento aéreo en adquisición en espiración. No se observa derrame pleural. Aumento de calibre de la aorta ascendente hasta 45 mm. Restantes vasos mediastínicos de calibre normal. Calcificaciones en el plano valvular aórtico y en la porción proximal de la aorta ascendente, así como en el arco aórtico y aorta descendente. Corazón de tamaño normal. Calcificaciones en arterias coronarias. No se observa derrame pericárdico. Linfonodos mediastínicos de morfología normal. Nódulo suprarrenal derecho de 20 mm con densidad menor a 10 UH. Esqueleto torácico sin lesiones destructivas.

Impresión:
Vidrio esmerilado bilateral que puede estar dado por enfermedad pulmonar difusa asociado a signos de bronquiolitis constrictiva. Enfisema pulmonar leve. Opacidad nodular en LSD de naturaleza indeterminada. Dilatación de aorta ascendente. Ateromatosis aórtica y coronaria. Nódulo suprarrenal derecho sugerente de adenoma.